Hallazgos: Vía aérea principal permeable. Divertículo traqueal posterolateral derecho. Leve engrosamiento de las paredes bronquiales. Atelectasias segmentarias basal anteromedial y basal posterior del lóbulo inferior izquierdo. No se observa focos de condensación ni nódulos pulmonares sospechosos. No se observa derrame pleural. Grandes vasos mediastínicos de calibre normal. Calcificaciones parietales aórticas y en troncos supraaórticos. Corazón de tamaño normal. Acentuadas calcificaciones en arterias coronarias. No se observa adenopatías mediastínicas. Esqueleto torácico sin lesiones destructivas. Signos de daño hepático crónico con hipertensión portal, descritos en tomografía de abdomen y pelvis reciente.
Impresión: Atelectasia basal izquierda. Ateromatosis aortocoronaria.